TC de tórax

Descripción de hallazgos:
Árbol traqueo-bronquial principal permeable. No se identifica imágenes de condensación. Pequeños nódulos pulmonares bilaterales, el mayor de ellos de 3 mm en el segmento superior del lóbulo inferior izquierdo. No se observa nódulos sospechosos. Superficies pleurales y pericardio sin alteraciones. Aumento de tamaño de la aurícula izquierda. Calcificación en el anillo mitral. Pequeños linfonodos retrocrurales derechos de hasta 6 mm, sin cambios. Linfonodo cervical inferior izquierdo de 14 mm, inespecífico. Grandes vasos mediastínicos de trayecto y calibre normales. Escasa ateromatosis aórtica en el arco aórtico y aorta descendente. Esqueleto torácico sin lesiones traumáticas ni infiltrativas evidentes.

Impresión diagnóstica:
Pequeños nódulos pulmonares bilaterales, inespecíficos, sin cambios. Dilatación auricular izquierda. Ateromatosis aórtica.